Descripción de hallazgos:
Examen técnicamente por acentuado artefacto de movimiento, con adecuada opacificación de la arteria pulmonar y sus ramas. No se observan defectos de llene en el árbol arterial pulmonar compatibles con trombos. Tronco de la arteria pulmonar de 21 mm de diámetro. Cámaras cardiacas de tamaño conservado, con relación VD/VI < 1. Grandes vasos mediastínicos de calibre conservado. Placas hipodensas y calcificadas parietales en el arco aórtico y en la aorta descendente. No se observan linfonodos mediastínicos aumentados de tamaño. Superficies pleurales y pericardio sin alteraciones. Árbol traqueo-bronquial principal permeable. Pulmones hipoinsuflados. No se observan imágenes de condensación ni nódulos mayores a 3mm. Vidrio esmerilado en ambos segmentos posteriores de los lóbulos inferiores, posiblemente por hipoinsuflación. Atelectasias subsegmentarias bibasales. Esqueleto torácico sin lesiones traumáticas ni infiltrativas evidentes. Incidentalmente, en cortes superiores de abdomen, se observa dilatación de la vía biliar intra y extrahepática, midiendo 16mm en el colédoco pancreático,sin factor obstructivo mediante este estudio.

Impresión:
Examen sin evidencias de tromboembolismo pulmonar. Dilatación de la vía biliar intra y extrahepática, sin factor obstructivo mediante este estudio.